Antecedente: Lesión de estirpe lipomatosa. Hallazgos El examen confirma la presencia de una lesión alargada bien delimitada intramuscular en el pectoral mayor derecho que mide 40 x 25 mm, de densidad homogénea en rango de tejido adiposo, sin componentes sólidos. No se demostró otras alteraciones de la pared torácica. El corazón y los grandes vasos mediastino son de calibre normal. Timo de tamaño y configuración normal. No se demostró adenopatías mediastínicas. Superficies pleurales, pericardio sin alteraciones. Tráquea y grandes bronquios permeables, pulmones poco insuflados. En el lóbulo inferior derecho hay un nódulo de 5mm (imagen de 231). Finas bronquiectasias cilíndricas en la língula. No se demostró lesiones óseas sospechosas.

Impresión diagnóstica:
Lesión de estirpe lipomatosa pectoral derecha. Bronquiectasias de la língula. Nódulo pulmonar de aspecto indeterminado, sugiero control con tomografía computada en 6 meses.